Hallazgos:
Tubo endotraqueal con extremo distal insinuado en bronquio fuente izquierdo. Menor compresión del bronquio fuente izquierdo, el que se encuentra de calibre normal, y permeable hacia distal. Tres tubos de drenaje mediastínicos ingresando vía subxifoidea, dos a derecha y uno a izquierda. Sonda enteral con extremo distal infradiafragmático. Catéter venoso subclavio derecho, con extremo distal en VCS. Catéteres de ECMO con extremos distales en aurícula derecha y en VCS. Leve reexpansión pulmonar bilateral, actualmente con focos difusos de relleno alveolar en las áreas reexpandidas, de predominio en LSI. Persisten las atelectasias bibasales. Leve - moderado derrame pleural izquierdo y laminar derecho, de menor cuantía que en examen previo. Corazón de tamaño conservado. Ya no se identifica la colección hemática del mediastino, con reexpansión de cámaras derechas, vasos pulmonares y VCS. Resto de grandes vasos mediastínicos sin cambios significativos. Hemopericardio, de menor cuantía. Prótesis valvular mitral y electrodos de estimulación epicárdicos, sin cambios. Ha aparecido un extenso hematoma intra-intermuscular, profundo al pectoral mayor izquierdo, que mide 12 x 4,7 x 17 cm, con volumen aproximado de 500 cc. Suturas de esternotomía continuas y corchetes metálicos en piel. Se ha hecho evidente una extensa área hipodensa de morfología triangular y base periférica en el lóbulo hepático derecho de aspecto isquémico. Resto del examen sin cambios significativos que consignar.